HALLAZGOS:
Hígado de morfología y densidad conservada. Pequeño lesión hipodensa probablemente quística en el segmento V. No se identifican otras lesiones focales. Vesícula, vía biliar, páncreas, bazo y glándulas supra renales sin alteraciones tomográficas evidentes. Riñones bien situados, de forma, tamaño y espesor cortical normal. Cálculo de 4 mm en el grupo caliciario inferior izquierdo, no obstructivo. Quiste cortical renal derecho de 2 mm. No se observa hidronefrosis ni colecciones peri renales. Vejiga distendida, de pared fina. Próstata y vesículas seminales de tamaño normal. Intestino delgado y colon de calibre conservado. Venas hepáticas, porta, esplénica, vasos mesentéricos, aorta y vena cava inferior de calibre normal y permeables. No se identifica líquido libre ni adenopatías retroperitoneales. Clavo endomedular bloqueado femoral izquierdo.

IMPRESIÓN:
Examen sin evidencias categóricas de una lesión contusa abdominal ni pelviana reciente. Nefrolitiasis izquierda no obstructiva. Quiste renal derecho de aspecto simple. Lesión hipodensa hepática probablemente quística.